TC de tórax
Hallazgos: Árbol traqueo bronquial principal permeable. No se evidencia foco de condensación pulmonar. Se observan al menos 10 pequeños nódulos en ambos campos pulmonares, el mayor de ellos de 4 mm, localizado en el segmento anterior del lóbulo superior derecho. No hay signos de derrame pleural ni neumotórax. Grandes vasos mediastínicos de calibre y trayecto conservado. Se observan algunas calcificaciones parietales en aorta y arterias coronarias. Corazón de tamaño conservado. No se observan linfonodos aumentados de tamaño a nivel mediastínico ni hiliar. Esófago yeyuno anastomosis, con sitio de anastomosis intratorácico.
Impresión: Pequeños nódulos pulmonares de naturaleza indeterminada. Ateromatosis cálcica aórtica y coronarias.